TC de tórax

Antecedentes:
Inmunodepresión secundaria. Síndrome febril.

Hallazgos:
Tráquea y bronquios permeables. Focos de condensación en los segmentos basales de ambos lóbulos inferiores. Banda atelectásicas subsegmentarias basales posteriores. Nódulos pulmonares bilaterales de contornos parcialmente definidos, de hasta 14 mm de diámetro, algunos peribroncovasculares y otros periféricos. No se observa derrame pleural. Aorta torácica y arteria pulmonar de calibre conservado. Corazón de tamaño normal. Adenopatías hiliares bilaterales, homogéneas. Linfonodos cervicales inferiores y axilares normales. Estructura ósea sin lesiones. Nódulos cutáneos y de hasta 14 mm.

Impresión:
Focos de condensación y nódulos bilaterales que impresionan en el contexto de una compromiso infeccioso. En el diagnóstico diferencial considerar infección por hongos. Adenopatías hiliares reactivas.